Informe de TC de tórax

Descripción de hallazgos:
Examen limitado por artefacto de movimiento respiratorio y adquisición en espiración. Árbol traqueo-bronquial principal permeable. Extenso enfisema centrolobulillar confluente, predominio en los lóbulos superiores, sin imágenes de condensación ni nódulos sospechosos. Atelectasia casi completa del lóbulo inferior izquierdo. Algunas opacidades en vidrio esmerilado peribroncovasculares en língula y lóbulo medio. Leve derrame pleural bilateral, mayor a izquierda, con discreto realce de la pleura visceral a este lado. Se observa una lóculo de derrame en el lóbulo superior izquierdo. Neumotórax laminar izquierdo. Tubo de drenaje pleural con extremo distal en el aspecto posterosuperior del espacio pleural izquierdo. Corazón de tamaño normal. Sin dilatación de cavidades derechas. No se observa derrame pericárdico. Tronco de la arteria pulmonar aumentado de calibre, mide hasta 44 mm. Ateromatosis calcificada aortica. Menor calibre de la vena yugular interna izquierda, ¿secuelas de trombosis? No se observan linfonodos mediastínicos aumentados de tamaño. No se observa gas ni colecciones líquidas en el mediastino. Enfisema de partes blandas de la pared torácica a izquierda. Cambios degenerativos de la columna dorsal, con un acuñamiento de los cuerpos vertebrales T8, T11 y lumbares altos, con preservación del muro vertebral posterior. Fracturas costales izquierdas no desplazadas, con signos de consolidación en evolución y fractura impactada de aspecto reciente del margen articular del tercio medio de la clavícula izquierda. Catéter central derecho con extremo distal en la unión cavo atrial.

Impresión:
Leve derrame pleural bilateral, mayor a izquierda, con pequeño lóculo en el lóbulo superior. línea neumotórax laminar izquierdo. Signos de hipertensión pulmonar. Extenso enfisema pulmonar bilateral. Fracturas costales izquierdas, de clavícula izquierda y de cuerpos vertebrales. Ateromatosis aórtica.